Tomografía computada de tórax
Hallazgos: Vía aérea principal permeable. Leve dilatación bronquial cilíndrica en los segmentos basales de los lóbulos inferiores, mayor a izquierda y en el segmento medial del lóbulo medio. No se observan focos de condensación ni nódulos pulmonares de carácter sospechoso. Aumento difuso de tamaño de la glándula tiroides, con pequeños nódulos hipodensos. Grandes vasos mediastínicos permeables y de calibre normal, placas de ateroma calcificadas parietales aórticas y en troncos supraaórticos. Corazón de tamaño normal, calcificaciones en los velos de la válvula aórtica y en arterias coronarias, no se observa derrame pericárdico. Pequeña hernia hiatal por deslizamiento. No se observaron adenopatías ni lesiones óseas de aspecto agresivo.
Impresión: Algunas bronquiectasias bibasales. Ateromatosis aortocoronaria. Bocio nodular. Pequeña hernia hiatal.